Tomografía computada de tórax

Hallazgos:
Árbol tráqueo-bronquial principal permeable. No hay focos de condensación. Pequeños nódulos pulmonares sin cambios significativos respecto de examen previo. Atelectasia parcial del lóbulo inferior izquierdo. Ascenso diafragmático izquierdo. Superficies pleurales lisas. No se observa derrame pleural. Corazón de tamaño normal. Clips quirúrgicos mediastínicos. Lesión nodular mediastínica superior de similar tamaño respecto a examen previo. Grandes vasos del mediastino de tamaño normal, permeables. Linfonodos mediastínicos de tamaño normal. Esqueleto torácico sin alteraciones. Suturas de esternotomía continuas.

Impresión diagnóstica:
Lesión nodular mediastínica y nódulos pulmonares sin cambios significativos.